TOMOGRAFÍA COMPUTADA DE TÓRAX
HALLAZGOS: Vía aérea principal permeable. Leve engrosamiento parietal bronquial. Áreas de retículo periférico en lóbulos inferiores, asociado a algunas bronquielectasias por tracción y tenue vidrio esmerilado difuso. Nodulillos centrolobulillares en vidrio esmerilado periféricos en lóbulos superiores. Enfisema paraseptal y centroacinar leve. No se identifican focos de condensación ni nódulos sospechosos. No se identifica derrame pleural ni neumotórax. Corazón de tamaño normal. No se identifica derrame pericárdico. Grandes vasos mediastínicos de trayecto normal. Tronco de la arteria pulmonar de calibre normal. Calcificaciones parietales del arco aórtico y aorta descendente. No se observa adenopatías mediastínicas Cambios degenerativos de la columna dorsal. No se identifica lesiones óseas traumáticas ni destructivas. La Pequeñas lesiones focales hepáticas de aspecto quístico.
IMPRESIÓN DIAGNÓSTICA: Enfisema y signos de enfermedad pulmonar relacionada a tabaco (bronquiolitis respiratoria / neumonía intersticial descamativa), con leve fibrosis bibasal. Ateromatosis aórtica.